TC de tórax
Hallazgos: Examen limitado por artefacto de movimiento. Se logra adecuada opacificación de la arteria pulmonar, aumentada de calibre a nivel de su tronco principal hasta 32mm. No se observan defectos de llene endoluminales sugerentes de trombos hasta nivel segmentario. Los grandes vasos mediastínicos de configuración habitual. Algunos linfonodos mediastínicos de tamaño dentro de límites normales. El árbol traqueo bronquial principal permeable, con imágenes compatibles con secreciones en el bronquio fuente derecho y en el bronquio para el lóbulo superior del inferior derecho. La evaluación del parénquima pulmonar es limitada. Fenómenos atelectásico bibasales. Bandas parenquimatosas densas que pueden ser de origen atelectásico en el lóbulo inferior derecho. Signos de enfisema paraseptal en el aspecto medial de los lóbulos superiores en forma bilateral. No hay signos de derrame pleural ni neumotórax. Corazón aumentado de tamaño, sin signos de derrame pericárdico.
Impresión: Evaluación limitada. Examen negativo para tromboembolismo pulmonar hasta el nivel segmentario. Fenómenos atelectásicos bibasales, mayores a derecha. Enfisema leve. Cardiomegalia. Aumento de calibre de la arteria pulmonar lo que sugiere hipertensión pulmonar.